Tomografía computada de tórax

Hallazgos:
Árbol traqueo-bronquial principal permeable. Múltiples áreas de vidrio esmerilado y focos de condensación de distribución periférica , algunas áreas asociadas a engrosamiento septal liso y el patrón empedrado, y bandas subpleurales, que comprometen todos los lóbulos pulmonares, de predominio en lóbulos inferiores y lóbulo superior derecho. Leve enfisema paraseptal y centrolobulillar en lóbulos superiores. No se identifican nódulos pulmonares de aspecto sospechoso. Leve derrame pleural derecho. No se observa derrame pleural a izquierda ni neumotórax. Corazón de tamaño normal. No se identifica derrame pericárdico. Grandes vasos mediastínicos de trayecto calibre normal. Ateromatosis aórtica No se identifican linfonodos mediastínicos mayores de 10 mm. No se observan lesiones óseas de aspecto sospechoso. En los segmentos visibles del abdomen destaca colecistolitiasis

Impresión diagnóstica:
Neumonía multifocal con patrón sugerente para COVID-19. Leve derrame pleural derecho. Leve enfisema pulmonar. Ateromatosis aórtica. Colecistolitiasis.